Informe de TC de tórax

Hallazgos:
Árbol traqueo-bronquial principal permeable. Opacidades en vidrio esmerilado perihiliares y distribución peribroncovascular, con respeto de la periferia pulmonar, que comprometen ambos campos pulmonares. Se identifican además numerosas formaciones quísticas de pared gruesa, de hasta 27 mm, sugerentes de neumatoceles. No se observan nódulos sospechosos. Superficies pleurales y pericardio sin alteraciones. Corazón de tamaño normal. Grandes vasos mediastínicos de trayecto y calibre normales. Adenopatía subcarinal de 10 mm. Esqueleto torácico sin lesiones traumáticas ni infiltrativas evidentes.

Impresión:
Los hallazgos descritos en el parénquima pulmonar son sugerentes de neumonia por Pneumocystis jiroveci.